Tomografía computada de tórax
Descripción de hallazgos: Árbol tráqueo-bronquial principal permeable. Pulmones bien insuflados, sin imágenes de condensación. Tenues micronódulos pulmonares que rodean las estructuras broncovasculares y patrón en vidrio esmerilado. Hay también algunos nódulos de mayor tamaño, menores de 3 mm. Opacidad nodular de 6 mm en el LII. No se observa derrame pleural. Grandes vasos mediastínicos de trayecto y calibre normal. Placas calcificadas en Aorta ascendente y cayado aórtico. Corazón de tamaño normal. Linfonodos mediastínicos levemente aumentados de tamaño.
Impresión: Hallazgos tomográficos concordantes con Sarcoidosis.